Tomografía computada de tórax

Hallazgos:
Se obtiene adecuada opacificación de la arteria pulmonar y sus ramas. Tronco de la arteria pulmonar de calibre normal (2,6 cms). No se observan imágenes endoluminales sugerentes de trombos. Árbol traqueobronquial principal permeable. Pulmones bien insuflados, no se observan masas. Finas bandas atelectásicas basales bilaterales. Atelectasia basal posterior izquierda. No se observa derrame pleural. Corazón de tamaño normal. No se observa derrame pericárdico. Adenopatías mediastínicas paratraqueales, la mayor de 17 mm. Llama la atención engrosamiento parietal asimetrico del esófago toráxico medio en relacion a adenopatias descritas.

Impresión:
Examen negativo para tromboembolismo pulmonar. Engrosamiento parietal de esófago toráxico con adenopatias mediastínicas que se sugiere evaluar con Endoscopia digestiva.